Tomografía computada de tórax

Hallazgos:
Cambios post quirúrgicos de una lobectomía inferior derecha. En la región basal y posterior del pulmón derecho se observa un foco de relleno alveolar con vidrio esmerilado adyacente de 1.9 cm de diámetro. No se observan otras imágenes nodulares ni focos de condensación. Leve derrame pleural derecho. En el mediastino no se observan linfonodos aumentados de tamaño. En la región hiliar derecha se visualiza leve aumento de partes blandas de aspecto nodular que pueden corresponder a cambios quirúrgicos. Grandes vasos mediastínicos de trayecto y calibre conservados. Corazón de tamaño normal. Leve cantidad de líquido pericárdico. Catéter de quimioterapia subclavio izquierdo con extremo en vena innominada. Leve aumento de densidad y pérdida de definición del contorno de la vena innominada. No puedo descartar trombosis pericatéter asociada. No se observa lesiones óseas destructivas. Colelitiasis múltiple como hallazgo incidental.

Impresión diagnóstica:
Cambios post quirúrgicos de lobectomía inferior derecha. Opacidad focal nodular basal derecha de naturaleza indeterminada. Se sugiere control en plazo no mayor de 3 meses. Leve derrame pleural derecho. Leve derrame pericárdico. Posible trombosis pericatéter.